Hallazgos: Vía aérea principal permeable, con algunas secreciones en la tráquea. Tubo traquea a 25 mm de la carina. Atelectasia completa del lóbulo inferior izquierdo y parcial del lóbulo superior izquierdo, este último con algunos focos de relleno alveolar. También hay algunos focos de relleno alveolar pequeños en el lóbulo inferior derecho. Leve a moderado derrame pleural izquierdo, mayor que en examen previo. Neumotórax laminar derecho. Desde la superficie pleural inferior del segmento lateral del lóbulo medio se observa un trayecto con gas hacia la piel a través de las partes blandas de la pared torácica, compatible con pequeña fístula. Se ha resuelto el trombo de la vena yugular interna izquierda. Restantes vasos del mediastino y corazón sin cambios significativos. No hay variaciones significativas de tamaño de la imagen sacular contrastada ubicada detrás de la raíz aórtica. Derrame pericárdico leve, menor que en examen previo. Catéteres centrales derechos con extremos en vena cava superior, el de mayor calibre presenta un acodamiento a nivel de partes blandas de la región supraclavicular. Sonda enteral avanzada a abdomen. Se ha retirado el tubo pleural derecho y los drenajes subxifoideos. No se observa colecciones líquidas mediastínicas. El hematoma paracardíaco izquierdo ha disminuido de tamaño y densidad. Han aumentado los signos de edema de la pared torácica inferior. La esternotomía no presenta variaciones. Resto del examen sin cambios significativos.